Informe de TC de tórax
Hallazgos: Examen algo limitado por artefactos de movimiento. Árbol traqueo bronquial principal permeable. Leve retículo subpleural en las porciones inferiores de los lóbulos superiores. Banda atelectásica por todo el borde posterior del lóbulo inferior derecho. No se observan otros focos de condensación o nódulos pulmonares sospechosos. Dilatación del tronco de la arteria pulmonar y todas sus ramas. El tronco de la arteria pulmonar mide 37 mm. Aumento de tamaño del corazón a expensas de cavidades derechas, relación VD/VI >1. Resto de los vasos mediastínicos de trayecto y calibre normales. Superficies pleurales y pericardio sin alteraciones. No se observan linfonodos mediastínicos aumentados de tamaño. Imagen de hipodensa redondeada en cuerpo vertebral de T2 y otra imagen hipodensa en T10 con centro calcificado. Lesión hiperdensa en 7mo arco costal anterior derecho, sin compromiso de las corticales, de aspecto benigno. Lesión quística, redondeada, de bordes calcificados, que mide 11 mm, ubicada en región posterior del lóbulo derecho hepático. Vesícula biliar distendida. Pequeña hernia diafragmática posterior izquierda con contenido graso.
Impresión diagnóstica: Sin evidencias de diseminación torácica. Signos de hipertensión pulmonar. Cardiomegalia.